Tomografía computada de tórax

Hallazgos:
Ha desaparecido el foco de condensación del lóbulo inferior izquierdo. No se han agregado nuevas opacidades pulmonares patológicas. El árbol traqueobronquial principal se observa permeable. No se observan linfonodos mediastínicos aumentados de tamaño. Escaso remanente tímico en mediastino anterior. Estructuras vasculares mediastínicas sin alteraciones. Cámaras cardiacas de tamaño normal. No se observa derrame pleural. No se observa derrame pericárdico.

Impresión:
La evolución de la imagen es compatible con un foco neumónico o un foco hemorrágico secundario a tromboembolismo pulmonar.